Informe de TC de tórax

Hallazgos:
Árbol tráqueo-bronquial principal permeable. Masa mediastínica anterior heterogénea y multilobulada, que mide 6,3 x 5,7 cm, presenta áreas de baja atenuación con densidad de partes blandas que pueden corresponder a zonas de necrosis, realza con el medio de contraste y engloba el tronco de la arteria pulmonar. No se observan calcificaciones ni tejido graso en el espesor de la masa. Grandes vasos mediastínicos de trayecto y calibre normal. Pulmones bien insuflados, sin imágenes de condensación ni nódulos. No se observa derrame pleural. No se observa linfonodos mediastínicos aumentados de tamaño. Corazón de tamaño normal.

Impresión:
Masa mediastínica anterior posiblemente de origen tímico